DESCRIPCIÓN DE HALLAZGOS: Árbol tráqueo-bronquial principal permeable. No se observa linfonodos mediastínicos aumentados de tamaño. Pulmones bien insuflados, no se observan imágenes de condensación ni nódulos. Opacidades subpleurales en ambos lóbulos inferiores, de carácter hipoventilario que desaparecen en decúbito prono Grandes vasos mediastínicos de calibre y trayecto normales. Corazón de tamaño normal. No se observa derrame pleural. Cambios posquirúrgicos en esófago distal.
IMPRESIÓN: Examen sin evidencias de compromiso torácico.